Hallazgos:
Árbol tráqueo-bronquial principal permeable. Grandes vasos mediastínicos de trayecto y calibre normal. Pulmones bien insuflados, sin sombras de condensación . Pequeño nodulo calcificado en el segmento basal posterior del lobulo inferior derecho, sin cambios. No se observa derrame pleural. No se observa linfonodos mediastínicos aumentados de tamaño. Corazón de tamaño normal. Cateter de quimioterapia en vena cava superior.

Impresión:
Examen sin hallazgos patológicos significativos.